TC DE TÓRAX
HALLAZGOS: Examen técnicamente adecuado, con opacificación apropiada de la arteria pulmonar y sus ramas. No se observan defectos de llenado en la circulación arterial pulmonar compatibles con trombos. Tronco de la arteria pulmonar de calibre normal, mide 20 mm de diámetro. Restantes grandes vasos mediastínicos de calibre normal. Cámaras cardiacas de tamaño conservado, con relación VD/VI < 1. Deformidad de la caja torácica, determinada por severa desviación de la columna dorsolumbar, con signos de remodelación ósea asociada a barra de fijación vertebral dorsolumnar. Árbol traqueo-bronquial principal permeable. Engrosamiento bronquial y secreciones en la vía aérea. Se observan algunas opacidades nodulares pequeñas y mal definidas de ubicación peribronquial, en ambos lóbulos inferiores. Sin focos de condensación. No se observa derrame pleural ni pericárdico. No se observan linfonodos mediastínicos aumentados de tamaño. Esqueleto torácico sin lesiones de aspecto agresivo. Atrofia de músculos erectores de la columna y psoas. Aumento de tamaño del lóbulo tiroideo izquierdo, de difícil caracterización, por artefacto de endurecimiento del haz. Hernia hiatal por deslizamiento, con un diámetro transverso máximo de 8 cm, con contenido hidroaéreo. Dilatación de la vía biliar extrahepática. Dilatación pielocalicial y a izquierda sin cambios.
IMPRESIÓN: Examen sin evidencias de tromboembolismo pulmonar. Engrosamiento bronquial bilateral inespecífico. Hernia hiatal.